Tomografía computada de tórax

Hallazgos:
Árbol traqueo-bronquial principal permeable. No se observan imágenes de condensación ni nódulos sospechosos. Han aparecido algunas opacidades en vidrio esmerilado de distribución peribroncovascular en el lóbulo inferior izquierdo. Opacidades reticulares bilaterales, de distribución periférica, asociadas a bronquiectasias y bronquilectasias por tracción, que no han mostrado variaciones significativas. No se observa panalización. Derrame pleural bilateral leve, mayor a izquierda, asociado a atelectasias pasivas basales posteriores, no presentes en examen previo. Pericardio sin alteraciones. Corazón de tamaño normal. Calcificaciones en el plano valvular aórtico y arterias coronarias. Grandes vasos mediastínicos de trayecto y calibre normales. El tronco de la arteria pulmonar mide 22 mm. Adenopatías hiliares bilaterales, subcarinales y paratraqueales inferiores derechas de hasta 20 mm, en la región subcarinal dispuestas en conglomerados, de mayor tamaño que en examen previo.. Adenopatía calcificada paratraqueal inferior derecha. Anastomosis esófago - enteral sin evidencias de complicación. Imágenes líticas en el primer arco costal derecho y imágenes erosivas en las corticales del quinto arco costal anterior derecho en algunos arcos costales posteriores izquierdos.

Impresión:
Opacidades en vidrio esmerilado en LII, no presentes en examen previo, que pueden estar en contexto inflamatorio-infeccioso. Enfermedad pulmonar difusa con fibrosis, sin cambios significativos. Derrame pleural bilateral leve, mayor a izquierda, no evidente en estudio previo. Adenopatías mediastínicas, de aspecto secundario, de mayor tamaño. Lesiones osteolíticas costales bilaterales de aspecto secundario.